Tomografía computada de tórax
Hallazgos: Examen técnicamente adecuado, con buena opacificación de la arteria pulmonar y sus ramas. Actualmente no se observan los defectos de llene en las arterias pulmonares descritos en el estudio previo, solo una imagen lineal no oclusiva residual en rama basal posterior del LID. No hay ramas pulmonares ocluidas ni estenoticas. Tronco de la arteria pulmonar mide 21 mm de diámetro. Cámaras cardiacas de tamaño conservado, con relación de VD/VI < 1. Grandes vasos mediastínicos de calibre y trayecto normales. Árbol tráqueo bronquial principal permeable. No observo focos de condensación ni nódulos sospechosos. No observo derrame pleural ni pericárdico. No observo linfonodos mediastínicos aumentados de tamaño. Esqueleto torácico sin lesiones traumáticas ni infiltrativas evidentes.
Impresión: Resolución de tromboembolismo pulmonar, sin signos tomograficos de hipertension pulmonar actual.